Informe de TC de tórax
Hallazgos: Tráquea y bronquios principales permeables. Parénquima pulmonar por de volumen normal, no se evidencian nódulos sospechosos. Corazón y grandes vasos mediastínicos de calibre normal, sin adenopatías mediastínicas ni hiliares. Varias lesiones intercostales hipodensas alargadas, que no ha variado. En la estructura ósea no se demostró lesión destructiva, persiste el acuñamiento vertebral descrito previamente.
Impresión: Sin signos de diseminación torácica. Lesiones intercostales, posiblemente neuromas, sin variaciones. Resto sin cambios.